Tomografía computada de tórax

Descripción de hallazgos:
Adecuada opacificación de la arteria pulmonar y sus ramas principales. No se observa defectos de llene en el árbol arterial pulmonar compatibles con trombos. Tronco de la arteria pulmonar de 31 mm de diámetro. Cardiomegalia global, con relación VD/VI < 1. No se observa linfonodos mediastínicos mayores de 10 mm. Derrame pleural bilateral, moderado a derecha y leve a izquierda, con atelectasias bilaterales de los segmentos basales posteriores de los lóbulos inferiores. Árbol traqueo-bronquial principal permeable. Ha progresado el compromiso alveolar en los lóbulos superiores, observándose actualmente además focos de condensación hacia el lóbulo medio, língula y segmentos basalesanteriores de los lóbulos inferiores. Además se identifica un patrón nodular centrolobulillar subyacente a las condensaciones. Esqueleto torácico sin lesiones traumáticas ni infiltrativas evidentes. Catéteres venosos subclavios derecho e izquierdo con sus extremos distales en la vena cava superior.

Impresión:
Examen sin evidencias de tromboembolismo pulmonar. Neumonía multifocal bilateral, con significativa progresión respecto de tomografía previa. Derrame pleural bilateral, moderado a derecha y leve a izquierda.